Hallazgos:
Árbol tráqueo-bronquial principal permeable. Pulmones bien insuflados, sin focos de condensación Linfonodos cisurales bilaterales. Nódulo de 6 mm en el segmento basal lateral izquierdo. Se identifican algunas imágenes quísticas en ambos campos pulmonares de hasta 7 mm. No se observa derrame pleural. No se observa linfonodos mediastínicos aumentados de tamaño. Corazón de tamaño normal, sin derrame pericárdico. Grandes vasos mediastínicos de trayecto y calibre normales.

Impresión:
Pequeño nódulo pulmonar izquierdo de naturaleza indeterminada. Resto del examen dentro de límites normales.